Tomografía computada de tórax

Descripción de hallazgos:
Aorta y arteria pulmonar de calibre normal. Corazón de tamaño conservado. No hay adenopatías mediastínicas. Tráquea y bronquios centrales permeables y de calibre normal. Opacidades pulmonares abundantes en “árbol en brote”, que con respecto a examen previo han aumentado de número y tamaño y se han agregado nódulos sólidos bien delimitados en el segmento basal anterior del lóbulo inferior derecho de 7 mm, y segmento superior del lóbulo inferior derecho de 9 mm, no evidente en estudio previo y que se encuentran en las cercanías del área de opacidad en vidrio esmerilado ya descritas. No observo derrame pleural ni pericárdico. No observo lesiones óseas.

Impresión:
Aumento en el número y tamaño de las opacidades en árbol en brote asociadas a nuevos nódulos pulmonares en la vecindad de estas lesiones, hallazgos muy sugerentes de lesión tuberculosa activa.